TC de tórax

Hallazgos:
En el territorio vascular pulmonar se observa un defecto de llene en arteria para el segmento superior del lóbulo inferior derecho compatible con un trombo. En el resto del territorio vascular pulmonar no se observan alteraciones. El tronco de la arteria pulmonar es de calibre normal, mide 27 mm. Corazón de tamaño normal. La relación VD - VI es menor de 1. Aorta torácica de trayecto y calibre conservado. No se observan adenopatías hiliares o mediastínicas. Tráquea y bronquios permeables. No se observan focos de condensación ni nódulos. No se observa derrame pleural.

Impresión:
Hallazgos compatibles con tromboembolismo pulmonar segmentario, sin signos de sobrecarga derecha.